TC de tórax

Hallazgos:
En el territorio vascular pulmonar no se observan defectos de llene que sugieran tromboembolismo. El tronco de la arteria pulmonar principal mide 34 mm. Corazón aumentado de tamaño. La relación ventrículo derecho - ventrículo izquierdo es menor de 1. La aorta ascendente mide 34 mm. y la descendente 29 mm. Arterioesclerosis aórtica. Linfonodos hiliares y mediastínicos normales. Ascenso significativo del hemidiafragma izquierdo que puede ser secundario a parálisis diafragmática. Condensación en los segmentos basales del lóbulo inferior izquierdo. Pequeño foco de vidrio esmerilado en el lóbulo superior izquierdo, inespecífico. Cisura de la ácigo como variante normal. Leve derrame pleural bilateral.

Impresión:
Examen negativo para tromboembolismo pulmonar. Cardiomegalia. Aumento de calibre del tronco de la arteria pulmonar. Ascenso del hemidiafragma izquierdo que puede ser secundario a parálisis diafragmática. Condensación en el lóbulo inferior izquierdo. Leve derrame pleural bilateral. Arterioesclerosis aórtica.